Descripción de hallazgos: Tráquea y bronquios permeables, de calibre conservado. Enfisema centrolobulillar y paraseptal con bulas bilaterales, mayores en los lóbulos superiores. No se observan nódulos pulmonares. Opacidades en vidrio esmerilado basal bilateral, de predominio cortical. Superficies pleurales sin hallazgos significativos. Grandes vasos de trayecto y calibre conservado. La aorta ascendente mide 34 mm y la aorta descendente 24 mm. Tronco de la arteria pulmonar principal mide 21 mm. Corazón de tamaño normal. Linfonodos mediastínicos sin alteraciones. Suturas metálicas esternales.
Impresión diagnóstica: Moderado enfisema pulmonar. Signos de enfermedad intersticial asociada al tabaco (DIP).